HALLAZGOS:
Tráquea y bronquios principales permeables. Secreción en tráquea. No se observan focos de condensación pulmonar. Atelectasias lineales subsegmentarias en língula y lóbulo medio. Ha regresado la condensación basal derecha, en su lugar se observa una zona de opacidad en vidrio esmerilado y bandas atelectásicas. Han regresado los signos de edema intersticial. Cavitación en el segmento superior del lóbulo inferior izquierdo, mide 9 mm., habiendo desaparecido gran parte de la condensación que la rodeaba. Ya no se observa el derrame pleural bilateral. Persiste derrame pericárdico, de leve menor cuantía en relación a tomografía previa. Corazón de tamaño aumentado. Grandes vasos mediastínicos de calibre y trayecto conservado. Catéter venoso central derecho con extremo distal insinuado en aurícula derecha. Linfonodos mediastínicos e hiliares menores de 10 mm. en su eje menor. Esqueleto torácico sin lesiones infiltrativas ni traumáticas evidentes.

IMPRESIÓN:
Regresión de gran parte de la condensación del LID. Resolución del edema pulmonar y desaparición del derrame pleural bilateral. Lesión pulmonar izquierda cavitada de similar tamaño en relación a estudio previo. Discreta disminución del derrame pericárdico.